TC DE TÓRAX
HALLAZGOS: Árbol traqueobronquial principal permeable. No se observa imágenes de condensación. Ha aparecido una opacidad nodular mal definida paracisural de hasta 17 mm en el segmento anterior del LSD. Los nódulos sólidos de 5 mm en el segmento anterior del LSD (imagen 90), de 2mm en el segmento lateral del LM (imagen 165) y de entre 3 y 5 mm en segmentos basales del lóbulo inferior derecho (imágenes 153, 173, 177), no muestran cambios significativos respecto a estudio previo . Imagen nodular de 3mm en el segmento medial del LM (imagen 145), que impresiona corresponder a impactación mucosa. También se observa otro pequeño nódulo de 3 mm pericisural izquierdo en língula (imagen 217) y de morfología triangular, con el aspecto de un linfonodo intrapulmonar, sin cambios. Pericardio sin alteraciones. No se observa derrame pleural. Grandes vasos mediastínicos de trayecto y calibre conservados. El tronco de la arteria pulmonar mide 25 mm. Corazón de tamaño normal. No se observa linfonodos mediastínicos aumentados de tamaño. Esqueleto torácico sin lesiones de aspecto infiltrativo evidentes.
IMPRESIÓN DIAGNÓSTICA: Ha aparecido una opacidad nodular mal definida en lóbulo superior derecho, que pudiera ser de origen inflamatorio infeccioso. Por seguridad y dado antecedentes se sugiere controlar en 6 a 8 semanas. Nódulos pulmonares bilaterales indeterminados, sin cambios.